Hallazgos:
Tráquea y bronquios principales permeables. Cisura accesoria del segmento medial del lóbulo inferior derecho, como variante anatómica. No se observan focos de condensación pulmonares ni nódulos sospechosos. Pequeños nódulos calcificados aislados, benignos. Superficies pleurales sin alteraciones. Corazón de tamaño normal. Pericardio fino. Grandes vasos mediastínicos de trayecto y calibre normal. No se observan linfonodos aumentados de tamaño. Tampoco hay evidencia de lesiones óseas de aspecto agresivo. Diminución de la densidad hepática forma difusa.

Impresión diagnóstica:
Sin hallazgos torácicos patológicos. Esteatosis hepática difusa.